Informe de TC de tórax
Antecedentes clínicos: Estudio preoperatorio de revascularización miocárdica.
Descripción de hallazgos: Árbol traqueo - bronquial principal permeable. No se identifica focos de condensación ni nódulos sospechosos. No se identifica derrame pleural ni pericárdico. Engrosamiento pleural nodular posterior superior derecho calcificado, inespecífico. Grandes vasos mediastínicos de trayecto y calibre normal. Algunas placas ateromatosas calcificadas del arco aórtico. No se observa calcificaciones en la aorta ascendente. Corazón de tamaño normal, con calcificaciones coronarias. No se identifican adenopatías mediastínicas ni hiliares. Disminución difusa de la densidad del hígado compatible con esteatosis.
Impresión: Ateromatosis aortocoronaria.